TC de tórax
Descripción de hallazgos: No se observan defectos de llene en el árbol arterial pulmonar que sugieran trombo. Tronco de la arteria pulmonar de 19 mm de diámetro. Cámaras cardíacas de tamaño conservado, con relación ventrículo derecho-ventrículo izquierdo menor a uno. Aorta torácica de calibre normal. Grandes vasos mediastínicos sin alteraciones. No se observan linfonodos mediastínicos aumentados de tamaño. Superficies pleurales y pericardio sin alteraciones. Arbol tráqueo-bronquial principal permeable. Atelectasias subsegmentarias basales derechas. Densidades reticulares basales periféricas izquierdas. Se observa un nódulo de 6 mm en el segmento basal lateral izquierdo (imagen 173). Esqueleto torácico sin lesiones traumáticas ni infiltrativas evidentes.
Impresión diagnóstica: Examen sin evidencias de tromboembolismo pulmonar. Pequeño nódulo pulmonar izquierdo de naturaleza indeterminada.